Hallazgos:
En el hemitórax derecho se observa una colección que se ubica en la región posterior y abarca casi la mitad de este hemitórax, en algunas zonas es espontáneamente hiperdensa, lo que es compatible con un sangramiento reciente, lo que es especialmente visible en la región superior. En la región inferior esta colección presenta densidad de líquido y probablemente corresponde a contenido sero-hemático. Hay gas en la región superior. El contorno anterior y lateral de ésta presenta una fina y delgada lámina de tejido adiposo lo que hace suponer que corresponde a una colección extrapulmonar, extrapleural. El pulmón se encuentra rechazado hacia anterior y el lóbulo inferior derecho completamente atelectásico. Rechazo de las estructuras del mediastino, el corazón hacia el lado izquierdo y el diafragma hacia inferior.. En la cavidad pleural derecha se observa escasa cantidad de líquido y leve neumotórax. El tubo de drenaje pleural se ubica en la región media en relación a la cisura mayor, por delante del pulmón atelectásico y separado de la colección previamente descrita. En hemitórax izquierdo se observa moderado derrame pleural asociado a condensación y disminución de volumen del lóbulo inferior izquierdo. Corazón de tamaño normal. El esófago torácico se observa de grosor y morfología normal, sin embargo en el área de contacto con la colección previamente descrita no se observa un claro plano de clivaje con ésta.

Impresión:
Gran colección extrapleural del hemitórax derecho más probablemente hemática, que al menos en parte corresponde a un sangramiento reciente, que rechaza las estructuras mediastínicas, el pulmón adyacente y el diafragma. Atelectasia del lóbulo inferior derecho. Leve derrame pleural derecho y leve neumotórax derecho. Moderado derrame pleural izquierdo asociado a condensación atelectásica en el lóbulo inferior.